TC de tórax
Descripción de hallazgos: Árbol tráqueo-bronquial principal permeable. Tronco de la arteria pulmonar de 36 mm de diámetro, valor sobre el límite superior normal. Ateromatosis cálcica del arco aórtico, aorta descendente y arteria subclavia izquierda. En la región apicolateral del hemitórax izquierdo se observa una colección extrapleural heterogénea, con áreas espontáneamente hiperdensas, que impresiona corresponder a un hematoma. Mide 6,9 x 2,9 x 8,5 cm, lo que equivale a un volumen estimado de 88 ml. Se asocia a fractura del primer arco costal izquierdo. Derrame pleural bilateral. Atelectasia pasiva de segmentos basales del LID y de segmento basal lateral y basal posterior del LII. Nódulo pulmonar de 3 mm de diámetro en lóbulo superior izquierdo Adenopatía paraesofágica derecha y paraórtica. Mínimas burbujas de gas en pericardio y espacio pleural izquierdo. Triple puente aorto-coronario, sobre la arteria coronaria derecha, arteria descendente anterior y arteria circunfleja. Ascenso del hemidiafragma derecho. Sutura metálica de esternotomía indemne. Cambios degenerativos multisegmentarios de columna dorsal. Enfisema subcutáneo cervical lateral izquierdo y en pared torácica superior izquierda. Estómago modificado quirúrgicamente. Se observa pequeño remanente gástrico anastomosado a asa intestinal.